TOMOGRAFÍA COMPUTADA DE TÓRAX
HALLAZGOS: Aorta ascendente, arco aórtico y aorta descendente de trayecto y calibre conservados. Adecuado origen de las ramas supra-aórticas. Tronco de la arteria pulmonar de 23 mm de diámetro. Cámaras cardiacas de tamaño conservado, con relación VD/VI < 1. Árbol traqueo-bronquial principal permeable. Superficies pleurales y pericardio sin alteraciones. No se observan imágenes de condensación ni nódulos sospechosos. Blebs pulmonares en ambos ápices pulmonares. No se observan linfonodos mediastínicos aumentados de tamaño. Esqueleto torácico sin lesiones traumáticas ni infiltrativas evidentes.
IMPRESIÓN: Examen sin hallazgos de significado patológico.